Hallazgos:
Pulmones bien insuflados, sin imágenes de condensación. Árbol tráqueo-bronquial principal permeable. Quistes enfisematosos múltiples de 10mm en LID Grandes vasos mediastínicos de trayecto y calibre normal. Múltiples calcificaciones de la aorta, principalmente en trayecto ascendente y arco aórtico. Ateromatosis de las arterias coronaria derecha y circunfleja anterior. Ateromatosis de la subclavia izquierda Imagen sugerente de stent en arteria coronaria izquierda. Dilatación cardiaca a expensas de las cavidades izquierdas. No se observan nódulos mayores de 4mm. No se observa derrame pleural. Banda parenquimatosa parcialmente calcificada en segmento basal posterior del LID. Engrosamiento pleural apical derecho de aspecto cicatricial. No se observa linfonodos patológicos mediastínicos aumentados de tamaño. El mayor de ellos de 6mm paratraqueal derecho. ID: Sin evidencia de diseminación toracica. Signos de Enfisema pulmonar. Cardiomegalia a expensas de cavidades izquierdas. Ateromatosis de la Aorta y arterias coronarias.